TC de tórax

Hallazgos:
Se logra adecuado contraste a nivel de arteria pulmonar y sus ramas segmentarias. Se identifica defecto de llene endoluminal a nivel de las ramas segmentarias posterior y lateral basal del lóbulo inferior derecho, compatibles con trombos. Arteria pulmonar de calibre normal, mide hasta 25 mm de diámetro máximo. La relación ventrículo derecho - ventrículo izquierdo es menor a 1 y no se observa desviación del tabique interventricular hacia la izquierda. Aorta toráxica, troncos arteriales supra aórticos y arteria pulmonar de calibre normales y permeables. Corazón de tamaño normal, sin derrame pericardico. Árbol tráqueo-bronquial principal de calibre normal y permeable. Pulmones bien insuflados. Se observa opacidad parenquimatosa con algunas áreas en vidrio esmerilado, en forma de cuña, que compromete el segmento posterior y parte del lateral basal del lóbulo inferior derecho, con algunas bandas atelectásicas adyacentes. No hay derrame pleural ni neumotórax. No se observa linfonodos mediastínicos mayores a 10 mm.

Impresión:
Hallazgos compatibles con tromboembolismo pulmonar segmentario posterior y lateral basal del lóbulo inferior derecho, sin signos de sobrecarga ventricular derecha, asociado a opacidad parenquimatosa sugerente de infarto pulmonar.